Tomografía computada de tórax

Descripción de hallazgos:
Aorta torácica permeable, elongada y con placas de ateromas parietales parcialmente calcificadas y en troncos supraaórticos, especialmente en arteria subclavia derecha. Origen de los troncos supraaórticos, tronco celiaco, arteria mesentérica superior y arterias renales permeables. La válvula aórtica impresiona tricúspide, con fusión de los velos izquierdo y anterior y extensas calcificaciones. Las medidas aproximadas de la raíz de la aorta son (en milímetros): · Plano valvular: 25. · Región sinusal: 40. · Unión sinotubular: 32. · Aorta ascendente: 50. Tronco de la arteria pulmonar de calibre normal. Corazón de tamaño conservado, con aumento de grosor de las paredes del ventrículo izquierdo. Calcificaciones en arterias coronarias. Linfonodos mediastínicos de tamaño normal. Vía aérea central permeable. No se observa focos de condensación. Pequeños nódulos pulmonares menores de 4 mm en el lóbulo superior derecho. No se observa derrame pleural. Pequeña hernia hiatal por deslizamiento. Imágenes quísticas renales bilaterales de hasta 6 mm.

Impresión:
Ateromatosis cálcica aórtica, de troncos supraaórticos y coronaria, con dilatación de aorta ascendente y raíz aórtica. Válvula aórtica bicúspide. Hipertrofia ventricular izquierda. Pequeños nódulos pulmonares derechos de naturaleza indeterminada.